Tomografía computada de tórax
Hallazgos: Árbol tráqueo-bronquial principal permeable. Grandes vasos mediastínicos de trayecto y calibre normal. Pulmones bien insuflados. En el lóbulo superior derecho se observa cuatro nódulos menores a 4mm, dos nódulos en el lóbulo medio de hasta 3mm, cuatro en el lóbulo inferior derecho de hasta 4mm, cinco de hasta 11mm en el lóbulo superior izquierdo y uno de 6 mm en el lóbulo inferior izquierdo, todos sin cambios con respecto a examen previo. No se observan imágenes de condensación. Leve enfisema paraseptal y centrolobulillar bilateral de predominio en lóbulos superiores. No se observa derrame pleural. No se observa linfonodos mediastínicos aumentados de tamaño. Corazón de tamaño normal.
Impresión diagnóstica: Nódulos pulmonares bilaterales, sin cambios respecto a examen previo. Leve enfisema pulmonar